INFORME DE TC DE TÓRAX

HALLAZGOS:
Árbol traqueobronquial principal permeable. Pulmones poco insuflados, sin focos de condensación. No se observan nódulos mayores de 5 mm en el parénquima insuflado. Nódulo pulmonar de aspecto poligonal en relación a cisura izquierda de 7 mm, que por sus características podría corresponder a linfonodo (imagen 177). Derrame pulmonar de densidad liquida, bilateral y de moderada cuantía, con atelectasia parcial de ambos lóbulos inferiores. Leve engrosamiento liso de los septos. Corazón de tamaño normal. Grandes vasos mediastínicos de trayecto y calibre normal. Linfonodos mediastínicos de tamaño normal. Pequeña adenopatía en cadena mamaria interna derecha de 6 mm. No se observan lesiones infiltrativas en esqueleto torácico. Nódulos tiroideos bilaterales de hasta 11 mm a izquierda. Sonda enteral con extremo distal infradiafragmático.

IMPRESIÓN:
Moderado derrame pleural bilateral. Engrosamiento septal liso, de aspecto congestivo. Pequeña adenopatía en cadena mamaria interna, de naturaleza indeterminada. Nódulos tiroideos.